Hallazgos:
Esternotomía y alambre de cerclaje, con dehiscencia en la porción proximal. Aumento de volumen de los tejidos blandos adyacentes a la estereotomía, con leve cantidad de líquido y solución de continuidad del plano cutáneo en la línea media de aproximadamente 32 x 17 x 92 mm, asociado a algunas burbujas aéreas, no visualizadas en examen previo. No se observan colecciones. El esternòn se observa con algunas erosiones y esclerosis. Traquea y bronquios principales permeables. Opacidades reticulares periféricas pulmonares bilaterales, asociadas a bronquiolectasias por tracción. A derecha se observan pequeños focos de relleno alveolar y opacidades en vidrio esmerilado parcheadas en todos los lóbulos, no visibles en TC previa. Derrame pleural bilateral. No se observa neumotórax. Linfonodos mediastínicos, hiliares derechos y retrocrurales aumentados de tamaño, mayor que en examen previo, el mayor de 18 mm paratraqueal derecho. En particular no se observa aumento evidente de la atenuación del tejido adiposo mediastínico ni colecciones. Grandes vasos de calibre normales. Aorta con placas de ateroma calcificadas parietales. Corazón aumentado de tamaño, a expensas de cavidades derechas, sin cambios. Leve derrame pericárdico, sin cambios. Signos de cirugía de revascularización miocárdica.

Impresión:
Signos de dehiscencia de esterenotomía, asociado a algunas burbujas aéreas y osteoliisis . Enfermedad pulmonar difusa con elementos de fibrosis, sin cambios. Vidrio esmerilado difuso a derecha y algunas opacidades de relleno alveolar, hallazgos que pueden corresponder a una infección sobreagregada. Adenopatías mediastínicas, hiliares derechos y retrocrurales, de mayor tamaño respecto a examen previo. Derrame pleural bilateral, no visualizado a derecha en examen previo. Cambios post quirúrgicos en mediastino anterior y signos de cirugía de revascularización miocárdica.